HALLAZGOS:
Árbol tráqueo-bronquial principal permeable. Grandes vasos mediastínicos de trayecto y calibre normal. Calcificaciones parietales en aorta toráxica. Pulmones bien insuflados, con compromiso multifocal caracterizado por la presencia de numerosas condensaciones, con cavitación de las del lóbulo superior, la mayor de 5,6cm en LSD. Se asocia a imágenes de árbol en brote bilaterales compatibles con diseminación broncogena , Linfonodos mediastínicos pretraqueales, subcarinales, paraesofágicos y ventana aorto pulmonar de hasta 13mm. No se observa derrame pleural. Corazón de tamaño normal.

IMPRESIÓN:
Neumonia multifocal cavitada con signos de diseminación broncógena y adenopatías mediastínicas. Los hallazgos descritos deben hacer plantear como primera posibilidad una TBC pulmonar activa.